Tomografía computada de tórax
Hallazgos: Árbol traqueo-bronquial principal permeable. Discreto engrosamiento de las paredes bronquiales. Nódulos sólidos de hasta 7 mm de diámetro en el segmento medial del LM (imagen 94) y de 5 mm en el segmento anterior del LSI (imagen 61), sin cambios. No han aparecido nuevos nódulos. Múltiples pequeños nódulos subpleurales bilaterales que no han presentado cambios respecto a examen previo. No se observan imágenes de condensación ni derrame pleural. Corazón de tamaño normal. Pericardio sin alteraciones. Grandes vasos mediastínicos de trayecto normal. El tronco de la arteria pulmonar mide 30 mm. No se observa linfonodos mediastínicos aumentados de tamaño. Leves cambios degenerativos de la columna dorsal. Esqueleto torácico sin lesiones traumáticas ni destructivas.
Impresión diagnóstica: Nódulos pulmonares bilaterales estables en número y tamaño.